TC de tórax
Descripción de hallazgos: Vía aérea principal permeable. Tapones mucosos en la vía aérea distal del segmento apicoposterior de lóbulo superior izquierdo. No se observa focos de condensación ni nódulos pulmonares. Sin derrame pleural. Aumento leve de tamaño de la glándula tiroides, con nódulos bilaterales. Grandes vasos mediastínicos permeables. Imagen hipodensa de 12 mm adosada a catéter en vena cava superior, a nivel de la convergencia de las venas braquiocefálicas. Corazón de tamaño normal. No se observa derrame pericárdico. Linfonodo de centro hipodenso de aproximadamente 7 mm en el eje menor retrocrural derecho. No se observa otras adenopatías según criterio de tamaño. Sin lesiones óseas de carácter agresivo. Reservorio de quimioterapia subcutáneo pectoral izquierdo, con extremo de catéter en vena cava superior. Catéter central derecho con extremo distal en la unión cavo atrial.
Impresión: Adenopatía retrocrural derecha. Bocio nodular. Posible trombo adosado a catéter en vena cava superior.